TC de tórax

Descripción de hallazgos:
Vía aérea principal permeable. Retículo subpleural difuso asociado a bronquiectasias y bronquiolectasias por tracción de predominio en lóbulos inferiores, asimétrico mayor a izquierda, con leve mayor cuantía que en estudio previo. No identifico panal. Enfisema centroacinar moderado y paraseptal sustancial. No observo focos de condensación ni nódulos sospechosos. No se identifica derrame pleural ni neumotórax. Corazón de tamaño normal. No se identifica derrame pericárdico. Calcificación de arterias coronarias y valvular aórtica. Grandes vasos mediastínicos de trayecto y calibre normales. Escasas calcificaciones parietales de la aorta. No se observan adenopatías mediastínicas. Algunos linfonodos hiliares parcialmente calcificados a derecha. No se identifican lesiones óseas traumáticas ni destructivas.

Impresión diagnóstica:
Enfisema y enfermedad pulmonar intersticial difusa con patrón de probable UIP, de leve mayor extensión en estudio previo. Calcificación aortocoronaria.